Antecedentes clínicos: Síndrome vena cava superior.
Hallazgos: Vena subclavia derecha de calibre normal y permeable, sin evidencia de trombos. Vena yugular interna derecha permeable y calibre levemente disminuido. Tronco braquiocefálico derecho se observa permeable, sin trombos en su interior. Vena yugular interna izquierda y vena subclavia izquierda permeable y calibre normal. El tronco venoso braquiocefálico izquierdo se observa ocluido. Importante estenosis de la vena cava superior con flujo filiforme en casi todo su trayecto. Abundante circulación colateral por la pared torácica, venas del mediastino, diafragmáticas y la vena ácigos. Vena cava inferior permeable y de calibre conservado. Aorta torácica y arteria pulmonar de calibre normal. Corazón con prominencia del VI. Tráquea y bronquios permeables, de calibre normal. No se observan focos de condensación ni nódulos sospechosos. No se observa derrame pleural.
Impresión: Estenosis suboclusiva de la vena cava superior. Oclusión del tronco venoso braquiocefálico izquierdo. Circulación colateral por la pared torácica y el mediastino.